Hallazgos: Línea venosa central econ extremo distal insinuándose en aurícula derecha. Árbol traqueo-bronquial principal permeable. Grandes vasos mediastínicos de trayecto y calibre normal. Moderado derrame pleural bilateral de bordes ligeramente lobulados hacia los lóbulos superiores, sin realce pleural asociado a condensación en los lóbulo inferiores que ha aumentado al comparar con examen previo. Vidrio esmerilado difuso parcheado que compromete ambos campos pulmonares, más acentuado que respecto a examen previo. Leve enfisema paraseptal. Linfonodos mediastínicos normales. Corazón de tamaño normal. No se observa derrame pericárdico.
Impresión diagnóstica: Moderado derrame pleural bilateral. Condensación basal bilateral en los lóbulos inferiores Focos de vidrio esmerilado inespecífico. En un contexto infeccioso puede corresponder a neumonía viral u oportunista.